TC de tórax
Descripción de hallazgos: Árbol traqueo-bronquial principal permeable. Persiste patrón de atenuación en mosaico por redistribución vascular y con algunos estigmas de patología de la vía aérea. Nódulo sólido subpleural de 3 mm en segmento apical del lóbulo superior derecho (imagen 70), no presente en estudio previo. No se observa derrame pleural. Persiste leve derrame pericárdico ya presente en estudios anteriores, de similar cuantía, que alcanza un grosor de 7 mm. Corazón de tamaño normal. Grandes vasos mediastínicos de trayecto y calibre normales. No se observan linfonodos mediastínicos mayores de 10 mm. Esqueleto torácico sin lesiones de aspecto infiltrativo ni destructivo evidentes. Pequeña imagen cistoídea en cuerpo vertebral de D4, de aspecto no agresivo y sin cambios. Nódulos tiroideos derecho y en istmo, este último con calcificación, sin cambios. Reservorio de quimioterapia en región pectoral derecha.
Impresión: Pequeño nódulo pulmonar en lóbulo superior derecho, no presente en estudio previo, de naturaleza indeterminada. Signos de enfermedad de la vía aérea pequeña. Leve derrame pericárdico, sin cambios significativos.